Informe de TC de tórax
Descripción de hallazgos: Examen técnicamente adecuado, con buena opacificación de la arteria pulmonar y sus ramas. No se observan defectos de llene en el árbol arterial pulmonar compatibles con trombos. Tronco de la arteria pulmonar de 26 mm de diámetro. Cámaras cardiacas de tamaño conservado, con relación VD/VI < 1. Calcificaciones parietales de la aorta a nivel del cayado y aorta descendente. Calcificaciones parietales de arterias coronarias. No se observan linfonodos mediastínicos aumentados de tamaño. Superficies pleurales y pericardio sin alteraciones. Árbol traqueo-bronquial principal permeable. Pulmones adecuadamente insuflados, sin imágenes de condensación. Pequeño nódulo de 3 mm en el LSD.
Impresión: Examen sin evidencias de tromboembolismo pulmonar. Pequeño nódulo pulmonar del LSD, de aspecto indeterminado. Ateromatosis cálcica de la aorta y de arterias coronarias.